TC de tórax
Hallazgos: Extensa condensación en el lóbulo inferior derecho que compromete el segmento basal anterior y parte del segmento basal lateral, con broncograma aéreo en su interior que impresiona corresponder a una progresión de un foco nodular presente en estudios anteriores. En la región central de esta condensación se observa un área hipodensa, de aspecto necrótico, con realce periférico con aspecto de un absceso. Linfonodos hiliares derechos aumentados de tamaño. No se observan otros focos de condensación. Superficies pleurales normales, sin derrame . Corazón y grandes vasos mediastínicos sin cambios. Persiste una linfonodo paratraqueal derecho levemente aumentado de tamaño. No se identifica lesiones óseas.
Impresión: Condensación que compromete los segmentos basal anterior y lateral del lóbulo inferior derecho, con signos de abscedación.